Tomografía computada de tórax

Hallazgos:
Traquea y bronquios permeables, de calibre normal. No se observan focos de condensación ni nódulos mayores de 5 mm. Superficies pleurales normales, sin derrame. Aorta torácica y arteria pulmonar de calibre conservado. Corazón de tamaño normal. Linfonodos hiliares y mediastínicos de tamaño normal. No se identifican lesiones óseas.

Impresión:
Examen sin hallazgos significativos.